TC de tórax

Hallazgos:
Secreciones en tráquea. Persiste contenido endoluminal del bronquio fuente izquierdo, con atelectasia casi completa del lóbulo inferior izquierdo. Re expansión parcial de las atelectasias del LID y de la língula. Se ha definido mejor una opacidad en vidrio esmerilado en el segmento posterior del lóbulo superior derecho, asociado a engrosamiento septal interlobulillar con apariencia de empedrado. El resto de las opacidades en vidrio esmerilado se han resuelto. Disminución del derrame pleural derecho. A izquierda persiste derrame pleural loculado de similar cuantía y morfología. Leve dilatación de ventrículo derecho, de 43 mm de diámetro transverso. No se observa derrame pericárdico. Grandes vasos mediastínicos de trayecto y calibre normal. Tronco de la arteria pulmonar mide actualmente 29 mm. Catéter venoso de inserción periférica derecho con extremo distal en vena braquiocefálica derecha. No se observan linfonodos mediastínicos aumentados de tamaño. Nódulo tiroideo izquierdo parcialmente exofítico de 8 mm sin cambios. No se observa lesiones óseas de aspecto agresivo en el esqueleto torácico.

Impresión diagnóstica:
Pequeño foco de vidrio esmerilado en LSD, de aspecto inflamatorio, inespecífico. Disminución de derrame pleural derecho. Derrame pleural izquierdo loculado sin cambios. Atelectasia parcial del LID, de menor cuantía. Contenido mucoso endoluminal bronquial izquierdo, con atelectasia secundaria del LII sin cambios. Resto sin cambios significativos.